TC de tórax

Hallazgos:
Tráquea y bronquios principales permeables. Pulmones levemente hiperinsuflados, con moderado enfisema de distribución preferente centrolobulillar y predominio en lóbulos superiores. En el lóbulo superior derecho hay un nódulo periférico de 8 mm (imagen 61), que contacta la pleura. Banda de atelectasia en ambas bases pulmonares. No se demostró derrame pleural ni pericárdico. Calcificación de la aorta y arterias coronarias. La imagen del abdomen superior muestran numerosas calcificaciones en el páncreas, sugerente de pancreatitis crónica.

Impresión:
Moderado enfisema. Nódulo pulmonar de aspecto indeterminado, se sugiere controlar con tomografía computada en tres meses.